Tomografía computada de tórax

Hallazgos:
Traqueostomía. Ha disminuido derrame pleural a derecha. Actualmente el derrame es bilateral de escasa cuantía. Atelectasias subsegmentarias bibasales. No se observan focos de condensación ni nódulos pulmonares. Ha disminuido el derrame pericardico. Actualmente es leve. Corazón de tamaño normal. Grandes vasos mediastínicos de trayecto y calibre normal. El tronco de la arteria pulmonar mide 28 mm. y la aorta ascendente mide 38 mm. No se observan linfonodos mediastínicos de mas de 10 mm de diámetro. Fractura del arco anterior de la 3ª-4ª-5ª-6ª costillas izquierdas. Fractura del arco anterior de la 4ª y 5ª costilla derechas Tubo pleural a derecha. El neumotórax es mínimo. Catéter venoso yugular derecho y catéter venoso izquierdo con sus extremos dístales a nivel de vena cava superior. Sonda de alimentación con llegada a estómago.

Impresión:
Leve derrame pleural bilateral, de menor cuantía que examen previo. Leve derrame pericardico de menor cuantía que examen previo. Fracturas costales conocidas.